TC DE TÓRAX

HALLAZGOS:
Árbol traqueo-bronquial principal permeable. . No se observa focos de condensación ni nódulos sospechosos. Bandas atelectásicas en lóbulo medio, língula y ambos lóbulos inferiores. No se identifica derrame pleural. Corazón de tamaño normal. Grandes vasos de calibre y trayecto conservados. Aorta y coronarias con calcificaciones parietales. No se observa linfonodos mediastínicos mayores a 10 mm. Esqueleto torácico sin lesiones traumáticas ni infiltrativas.

IMPRESIÓN:
Sin hallazgos de diseminación en tórax de primario conocido. Bandas atelectásicas en lóbulo medio, língula y ambos lóbulos inferiores. Ateromatosis aortocoronario.